Informe de TC de tórax

Descripción de hallazgos:
Se identifica disminución de calibre del bronquio fuente izquierdo, en relación a compresión extrínseca adenopatías mediastínicas. Restantes segmentos del árbol tráqueo-bronquial principal de calibre normal y permeable. Pulmones bien insuflados. En relación al segmento anterior del lóbulo superior izquierdo se identifica masa densa, heterogénea, que realza con el medio de contraste, con cavitación en su interior, mide 87 x 69 x 76 mm, que infiltra el mediastino medio, englobando a la rama izquierda de la arteria pulmonar, disminuyendo su calibre, permaneciendo permeable. Imágenes en vidrio esmerilado difusas a derecha, de predominio en la base- Nódulo en segmento apical del lóbulo superior derecho, que mide 7 mm. Hacia los segmentos basales el lóbulo inferior derecho, se observan nódulos cavitados de hasta 10 mm. No hay derrame pleural ni neumotórax. Aorta torácica, troncos arteriales supra aórticos y arteria pulmonar de calibre normales y permeables. Corazón de tamaño normal, sin derrame pericardico. Adenopatías mediastínicas mediastínicos mayores a 10 mm. Adenopatías en el hilio derecho. No se identifica compromiso óseo.

Impresión:
Masa pulmonar cavitada izquierda de aspecto neoplásico que infiltra mediastino, asociada a múltiples adenopatías mediastínicas y nódulos cavitados a derecha. Patrón en vidrio esmerilado a derecha, pudiera corresponder a proceso infeccioso en evolución, correlacionar ocn antecedentes clínicos, de estimarse necesario controlar.